Descripción de hallazgos:
Se obtiene adecuado contraste en arteria pulmonar y sus ramas principales. Arteria pulmonar y sus ramas lobares y segmentarias permeables, de calibre y trayecto conservados, sin imágenes intraluminales sugerentes de trombos. El tronco de la arteria pulmonar mide 20 mm y la relación ventrículo derecho, ventrículo izquierdo es menor a 1. Aorta de trayecto y calibre normales Cavidades cardíacas de características habituales, no se ve derrame pericardico. No observo linfonodos mediastinicos aumentados de tamaño. Tráquea y bronquios principales permeables. No se identifican condensaciones pulmonares, derrame pleural o neumotórax.

Impresión diagnóstica:
Exámen sin signos actuales de TEP hasta ramas segmentarias.